Informe de TC de tórax

Hallazgos:
Examen técnicamente adecuado, con buena opacificación de la arteria pulmonar y sus ramas. Se identifica defectos de llene central compatibles con trombos en rama segmentaria y subsegmentarias para el lóbulo inferior derecho, también en ramas segmentarias y subsegmentarias del lóbulo inferior izquierdo Dilatación del tronco de la arteria pulmonar de 33 mm de diámetro. Dilatación de cámaras cardiacas derechas, con relación VD/VI > 1. Aorta torácica de calibre normal, con calcificación del arco aórtico. No se observan linfonodos mediastínicos aumentados de tamaño. Ganglios calcificados en la región subcarinal y paratraqueal. Superficies pleurales y pericardio sin alteraciones. Árbol traqueo-bronquial principal permeable. Desviación de la tráquea hacia la derecha por retracción del lóbulo superior derecho. Atelectasia cicatricial total del LSD y LM, y parcial del LSI y língula. Extensas bronquiectasias de distribución difusa asociadas a imágenes de impactación mucosa y opacidades irregulares periféricas de lóbulos superiores de aspecto cicatricial, ya visibles en estudio previo. Focos de condensación en ambos lóbulos inferiores, mayor a izquierda, algunos de ellos periféricos y de base pleural Esqueleto torácico sin lesiones traumáticas ni infiltrativas evidentes. Hernia hiatal por deslizamiento.

Impresión diagnóstica:
Examen compatible con tromboembolismo pulmonar de ramas segmentarias y subsegmentarias de los lóbulos inferiores. Focos de condensación en los lóbulos inferiores que pueden estar en contexto inflamatorio - Infeccioso o corresponder a áreas de infarto pulmonar. Signos de hipertensión pulmonar. Extensas secuelas parequimatosas pulmonares con atelectasias cicatriciales bilaterales de predominio en lóbulos superiores. Bronquiectasias difusas, asociada a impactación mucosa en vía aérea pequeña. Hernia hiatal por deslizamiento. Ateromatosis aórtica.